Tomografía computada de tórax

Hallazgos:
Vía aérea principal permeable. No se observa focos de condensación ni nódulos sospechosos. No se observa derrame pleural. Grandes vasos mediastínicos de calibre conservado, con calcificaciones parietales aórticas, algunas a nivel de la raíz. Corazón de tamaño conservado. Extensas calcificaciones en arterias coronarias. Linfonodos mediastínicos e hiliares de tamaño normal, uno de ellos parcialmente calcificados.

Impresión:
Ateromatosis cálcica aórtica y de arterias coronarias.